TC de tórax

Descripción de hallazgos:
Adecuada representación del territorio arterial pulmonar con la inyección de contraste endovenoso. No se observa defectos que sugieran trombosis. No ramas ocluidas ni estenóticas. El tronco de la arteria pulmonar es de calibre normal. Corazón de tamaño conservado, sin dilatación del ventrículo derecho. No hay derrame pleural ni pericárdico. En el parénquima pulmonar no observo opacidades sugerentes de infarto. Aorta torácica de calibre normal, sin evidencias de disección ni hematoma moral.

Impresión diagnóstica:
Sin evidencias de tromboembolismo actual.